Descripción de hallazgos: Árbol tráqueo-bronquial principal permeable. Grandes vasos mediastínicos de trayecto y calibre normal. Nódulo de 4 mm en el segmento apicoposterior del lobulo superior izquierdo, sin variación. Dos nódulos de 3 mm en el segmento superior del lóbulo inferior izquierdo, paracisurales, sin cambios. Ha aparecido un nódulo de 4 mm en el segmento anterior del LSI que no estaba presente en estudio anterior No se observa derrame pleural. No se observa linfonodos mediastínicos aumentados de tamaño. Corazón de tamaño normal.
Impresión: Pequeños nódulos pulmonares descritos en estudio previo sin cambios. Aparición de un nódulo pulmonar de 4 mm en el LSI.